TC de tórax
Hallazgos: Árbol traqueo-bronquial principal permeable. Leve engrosamiento de las paredes bronquiales. Pulmones adecuadamente insuflados, sin imágenes de condensación ni nódulos sospechosos mayores de 3 mm. Superficies pleurales y pericardio sin alteraciones. Corazón de tamaño normal. Dispositivo de marcapasos en hemitórax superior izquierdo, con electrodos cuyos extremos se encuentran en aurícula y ventrículo derechos. Grandes vasos mediastínicos de trayecto y calibre normales. Ateromatosis cálcica aórtica y de troncos supra aórticos. No se observan linfonodos mediastínicos aumentados de tamaño. Esqueleto torácico sin lesiones traumáticas actuales ni infiltrativas evidentes. Secuelas de fractura de los arcos costales posteriores 7 y 8 izquierdos.
Impresión: Sin evidencias de diseminación torácica. Ateromatosis cálcica aórtica y de troncos supra aórticos.